Tomografía computada de tórax

Descripción de hallazgos:
Árbol traqueo bronquial principal permeable. Engrosamiento de las paredes bronquiales en el lóbulo medio. No se observa imágenes de condensación. Nódulo de 3 mm en segmento apical del lóbulo superior derecho (imagen 48). Nódulos de 4 mm en segmento posterior de lóbulo superior derecho (imagen 120) y apicoposterior de lóbulo superior izquierdo (imagen 70 y 82). Superficies pleurales y pericardio sin alteraciones. Corazón de tamaño normal. Ateromatosis cálcica de arterias coronarias. Grandes vasos mediastínicos de trayecto y calibre normal. Ateromatosis cálcica del arco aórtico y aorta descendente y vasos supraaórticos. No se observa linfonodos mediastínicos aumentados de tamaño. Esqueleto torácico sin lesiones traumáticas ni destructivas. Nódulo tiroideo izquierdo de 8 mm. Hernia hiatal por deslizamiento con ascenso del fondo gástrico a la cara torácico. Esófago distendido con contenido hidroaéreo. Hernias posterolaterales bilaterales, con contenido adiposo.

Impresión:
Nódulos pulmonares bilaterales de naturaleza indeterminada. Ateromatosis aortocoronaria y de vasos supraaórticos. Nódulo tiroideo izquierdo. Hernia hiatal.